INFORME DE TC DE TÓRAX
HALLAZGOS: Artefactos de movimiento que limitan parcialmente la evaluación. Tráquea y bronquios: permeables. Leve engrosamiento paredes bronquiales. Parénquima: Atelectasia parcial de los segmentos basales del lóbulo inferior izquierdo y ascenso del hemidiafragma izquierdo, sin cambios. Opacidad nodular de 9 mm en segmento posterior del lóbulo superior derecho, sin cambios. No se identifican imágenes de condensación. Pleura: derrame pleural bilateral leve sin signos de loculación. Corazón de tamaño normal. No se observa derrame pericárdico. Arteria pulmonar de calibre normal. Aorta: ateromatosis de aorta torácica y de vasos supraaórticos. Ateromatosis coronaria. Linfonodos mediastínicos e hiliares de tamaño normal. Esófago normal. Esqueleto torácico: cambios degenerativos de columna dorsal. Pared torácica: atrofia muscular.
IMPRESIÓN: Sin hallazgos sugerentes de un compromiso infeccioso en el tórax. Aumento del derrame pleural derecho. Aparición de leve derrame pleural izquierdo. Opacidad nodular derecha, sin cambios. Resto sin cambios.